Hallazgos: Se obtiene contraste adecuado de la arteria pulmonar. Tronco de la arteria pulmonar de calibre normal. No se observa imágenes de trombo en el lecho arterial pulmonar. Árbol tráqueo-bronquial principal permeable. Grandes vasos mediastínicos de trayecto y calibre normal. Pulmones bien insuflados, sin sombras de condensación ni nódulos. No se observa derrame pleural. No se observa linfonodos mediastínicos aumentados de tamaño. Corazón de tamaño normal. Fractura del arco anterior de la sexta costilla derecha, con callo óseo en formación.
Impresión: Examen negativo para tromboembolismo pulmonar Fractura costal derecha.